Informe de TC de tórax

Descripción de hallazgos:
El examen limitado por artefacto de movimiento respiratorio. Árbol tráqueo bronquial principal permeable. En el parénquima pulmonar se observa opacidades dependientes en ambos lóbulos inferiores que impresionan de naturaleza hipo ventilatoria. No observo foco de condensación. Banda atelectásica en segmentos basales a izquierda. No observo derrame pleural. Múltiples linfonodos en región paratraqueal inferior y subcarinal, si bien no mayores de 10 mm. Aorta torácica de calibre normal. La arteria pulmonar tiene un calibre de 3,2 cm. En la aorta torácica mantiene calibre normal. Corazón globalmente aumentado de tamaño, hipertrofia concéntrica del ventrículo izquierdo. Derrame pericárdico laminar de distribución anterior.

Impresión:
No se demostró foco neumónico. Cardiomegalia, hipertrofia concéntrica ventrículo izquierdo.